TOMOGRAFÍA COMPUTADA DE TÓRAX
DESCRIPCIÓN DE HALLAZGOS: Arbol traqueo-bronquial principal permeable. No hay imágenes de condensación ni nódulos sólidos mayores a 3 mm. Superficies pleurales y pericárdicas sin alteraciones. No hay derrame pleural. Grandes vasos mediastínicos son de tamaño y trayecto conservado. Aorta ascendente mide 29 mm. Aorta descendente 21 mm y tronco de la arteria pulmonar 24 mm. Leve engrosamiento de la pared de la aorta ascendente y el cayado sin otras alteraciones visibles que pueden ser secundarias sólo a ateromatosis. Circulación pulmonar conservada. Silueta cardíaca de tamaño normal. No se observan linfonodos mediastínicos aumentados de tamaño. Esqueleto torácico sin lesiones expansivas ni líticas. Hígado disminuido de tamaño, con contornos nodulares. No se observan lesiones focales evidentes.
IMPRESIÓN: Examen sin hallazgos significativos torácicos.